Tomografía computada de tórax

Descripción de hallazgos:
Vía aérea principal permeable, con dilatación de la tráquea, bronquios principales y segmentarios. Vidrio esmerilado asociado a engrosamiento intra e interlobulillar (empedrado) y bronquielectasias por tracción en ambos lóbulos inferiores y lóbulo medio, de predominio basal y a derecha. Focos de condensación extensos en ambos lóbulos inferiores y en menor medida a lóbulo medio. Nódulos calcificados en lóbulo inferior, el mayor de 7 mm de diámetro. Neumotórax leve a izquierda. No identifico derrame pleural significativo. Corazón de tamaño normal. Leve derrame pericárdico. Calcificaciones del anillo valvular mitral y del plano valvular aórtico. Grandes vasos mediastínicos de trayecto y calibre normales. Ateromatosis calcificada de la aorta y en coronaria descendente anterior. Adenopatía paratraqueal inferior derecha de 10 mm Secuela de fractura costales en arcos posteriores a izquierda y del manubrio esternal. No identifico lesiones óseas de aspecto destructivo en el esqueleto torácico.

Impresión diagnóstica:
Neumonía multilobar, con patrón atípico para COVID- 19. Enfermedad intersticial difusa con patrón probable UIP. Neumotórax leve a izquierda. Adenopatía paratraqueal inferior derecha. Ateromatosis aórtica y coronaria.